Hallazgos: Estenosis de tráquea superior con diámetro de hasta 7 mm, inferior a la cual se observa prótesis traqueal permeable que alcanza hasta la carina. Bronquios principales permeables. Atelectasias de ambos segmentos apicales de lóbulos superiores asociado a conglomerado de nódulos calcificados de hasta 6 mm de diámetro. Granulomas calcificados. Bronquiectasias quísticas agrupadas en el segmento basal posterior del lóbulo inferior derecho. Tenues opacidades en vidrio esmerilado en língula, de probable origen inflamatorio. Atelectasia parcial de casi de los segmentos del lóbulo inferior izquierdo, mayor en el segmento basal lateral y posterior asociada a leve derrame pleural ipsilateral y neumotórax, tabicado. Pericardio fino, no se observa derrame pleural. Corazón de tamaño normal. Grandes vasos mediastínicos de trayecto y calibre conservado. Calcificaciones del arco aórtico y aorta descendente. Algunos linfonodos calcificados en mediastino. No se observan adenopatías mediastínicas. Sutura metálica en relación a los arcos posteriores de la sexta, séptima y octava costilla izquierda. Fracturas costales. Cambios degenerativos en columna tóraco-lumbar. No se observan lesiones infiltrativas evidentes en el esqueleto torácico. Pequeña colección de pared torácica izquierda de 11 mm de grosor sin variaciones. Cambios postquirúrgicos de esofagectomía total.
Impresión diagnóstica: Estenosis de la tráquea torácica. Migración del stent hacia inferior, sin relación con esta estenosis. Leve hidroneumotórax asociado a atelectasia del lóbulo inferior izquierdo. Bronquiectasias quísticas agrupadas en el lóbulo inferior derecho.